Tomografía computada de tórax

Descripción de hallazgos:
Árbol tráqueo-bronquial principal de calibre normal y permeable. Pulmones bien insuflados, sin condensación ni nódulos. No hay derrame pleural ni neumotórax. Aorta toráxica, troncos arteriales supra aorticos y arteria pulmonar de calibre normales y permeables. Corazón de tamaño normal, sin derrame pericardico. No se observa linfonodos mediastínicos mayores a 10 mm. Múltiples fracturas costales antiguas. Fractura costal (T10) izquierda, no desplazada. En forma incidental se identifica lesión focal hepática de 16 mm, redondeada, bien definida, que realza tras la administración del medio de contraste.

Impresión:
Fractura costal izquierda (T10), sin desplazamiento. No hay evidencias de contusión pulmonar. Numerosas fracturas costales antiguas. Pequeño hemangioma hepático del lóbulo derecho, sin cambios respecto a control previo.